Informe de TC de tórax
Descripción de hallazgos: Árbol traqueo-bronquial principal permeable. No hay variaciones de los cambios óseos y de las partes blandas de la pared torácica izquierda. Condensación de base pleural en língula y segmento anteromedial del lóbulo inferior izquierdo, asociado a disminución de volumen, bronquiectasias y bronquielectasias, no hay opacidades pulmonares nuevas. Patrón de vidrio esmerilado en mosaico difuso bilateral, compatible con atrapamiento aéreo. No se observan nódulos sospechosos. Persiste derrame pleural izquierdo de leve cuantía, y derrame pericárdico. Corazón de tamaño normal Grandes vasos mediastínicos de trayecto y calibre normales. Placas ateromatosas en ramas supra-aórticas, arco aórtico y segmento descendente. Linfonodos mediastínicos subcarinales de hasta 14 mm sin cambios. Adenopatía cervical inferior derecha de 11 mm. Cambios degenerativos en columna vertebral
Impresión: Sin cambios respecto a examen previo.